TC de tórax
Descripción de hallazgos: Examen técnicamente adecuado, con buena opacificación de la arteria pulmonar y sus ramas. No se observa defectos de llene sugerentes de trombos. Tronco de la arteria pulmonar mide 32 mm, mayor que en examen previo. Grandes vasos mediastínicos de calibre normal. Variante bovina como variante anatómica. Cámaras cardíacas de tamaño conservado, con relación VD/VI menor a 1. Superficie pericárdica sin alteraciones. No se observa derrame pleural. Adenopatías paratraqueales inferiores derechas y subcarinal de hasta 11 mm, sin cambios. Árbol traqueobronquial principal permeable. Ha progresado el patrón condensante multifocal, con persistencia de opacidades en vidrio esmerilado con algunas áreas de engrosamiento septal con patrón de empedrado, de similar distribución, mayor en lóbulos inferiores y a izquierda. En el esqueleto torácico no se observa lesiones óseas destructivas.
Impresión: Examen sin evidencia de tromboembolismo pulmonar. Compromiso pulmonar multifocal con progresión del patrón condensante, de similar distribución que en estudio previo. Tronco principal de la arteria pulmonar dilatado, sugerente de hipertensión pulmonar. Resto sin modificaciones significativas.